HALLAZGOS:
Examen técnicamente insuficiente, con escasa opacificación de las ramas de la arteria pulmonar, homogeinización parcial de contraste en ramas principales y artefacto de movimiento hacia las bases, en estas condiciones no se observan defectos de llene en el árbol arterial pulmonar compatibles con trombos en los segmentos arteriales evaluables. Tronco de la arteria pulmonar de 27 mm de diámetro. Cámaras cardiacas de tamaño conservado, con relación VD/VI < 1. Leve ateromatosis coronaria. Grandes vasos mediastínicos de calibre habitual. Mínima ateromatosis aórtica. No se observan linfonodos mediastínicos aumentados de tamaño. Superficies pleurales y pericardio sin alteraciones. Árbol traqueo-bronquial principal permeable. Pulmones parcialmente insuflados, sin imágenes de condensación ni nódulos sospechosos. Trazas de enfisema centroacinar en el segmento superior del lóbulo inferior izquierdo. Esqueleto torácico sin lesiones de aspecto agresivo. En las porciones visibles del abdomen se identifica colecistolitiasis y lesiones hipodensas renales bilaterales.

IMPRESIÓN:
Examen limitado, en éstas condiciones no se identifican signos categóricos de tromboembolismo pulmonar en segmentos arteriales evaluables. Se sugiere controlar. Leve enfisema pulmonar. Leve ateromatosis aortocoronaria. Colecistolitiasis.